Hallazgos: Se logra adecuada opacificación de la arteria pulmonar y y sus ramas. Arteria pulmonar mide 3 cm a nivel del tronco. Se observa defecto de llene a nivel de la arteria interlobar derecha con extensión al origen de la arteria para el lóbulo medio compatible con un trombo. Relación VD/VI menor a 1. Árbol tráqueo-bronquial principal permeable. Ya no se observa tubo endotraqueal. Grandes vasos mediastínicos de trayecto y calibre normal. La condensación y atelectasia del lóbulo superior derecho descrito en examen previo ya no son visibles. Se observa imágenes de condensación a nivel del segmento superior del lóbulo inferior derecho y a nivel de ambas bases pulmonares, probablemente atelectásicas. A nivel de la língula se observa imágenes de retículo intralobulillar. No se observa derrame pleural. No se observa linfonodos mediastínicos aumentados de tamaño. Corazón de tamaño normal. Sonda enteral con extremo distal a nivel de la cámara gástrica.
Impresión: Tromboembolismo pulmonar sin signos de sobrecarga derecha.